Tomografía computada de tórax
Hallazgos: Vía aérea principal permeable, con algunas secreciones traqueales. Leve engrosamiento difuso de las paredes bronquiales. Leve enfisema paraseptal y centrolobulillar apical derecho. No se observa focos de condensación ni nódulos pulmonares mayores de 5 mm. Superficies pleurales y pericardio sin alteraciones. Corazón de tamaño normal. Grandes vasos mediastínicos presentan calibre normal. Persiste la ausencia de representación de la vena yugular interna derecha, de similares características con respecto a estudio anterior, sugerente de trombosis crónica. Linfonodos mediastínicos menores de 10 mm. Esqueleto torácico sin lesiones destructivas. Nódulo con densidad tejido adiposo bien delimitado en el plano muscular de la pared torácica posterolateral derecha de 63 mm, posiblemente lipoma. Pequeña discontinuidad del hemidiafragma izquierdo de 9 mm ocupada por tejido adiposo. Reservorio de quimioterapia en región pectoral izquierda con catéter con extremo distal en vena cava superior.
Impresión: Examen sin evidencia de diseminación torácica de primario conocido y sin variaciones significativas con respecto a TC previo.